Informe de TC de tórax

Hallazgos:
Espacio post neumonectomía, con contenido líquido,. Ascenso de prácticamente la totalidad del hígado y la vesícula biliar hacia el hemitórax derecho. Árbol tráqueo bronquial principal permeable, existe amputación quirúrgica del bronquio principal derecho, con suturas metálicas en su extremo. Los segmentos evaluables se observan permeables. Pulmón izquierdo moderadamente insuflación, con algunos fenómenos hipoventilatorios hacia los segmentos posteriores y opacidad en vidrio esmerilado en la língula. Se logra tras la administración del medio de contraste adecuada opacificación de la arteria pulmonar, la que es de calibre normal nivel de su tronco principal. Se observa defecto de llene a nivel de la rama principal derecha, lingular y en los segmentos basales del lóbulo inferior izquierdo. Derrame pleural a izquierda. No hay evidencias de neumotórax. Adenopatías mediastínica, de ubicación paratraqueal, prevascular, paracardíaca, mamarias internas e interaorto cava, la mayor de ellas mide aproximadamente 14 mm. Corazón de tamaño normal. Derrame pericardico leve. Imagen de apariencia quistica de 2,5 cm en cavidad pericárdica a nivel del ápex

Impresión diagnóstica:
Tromboembolismo pulmonar, que compromete las ramas principal derecha, lingular y parcialmente los segmentos basales del lóbulo inferior izquierdo. Neumonectomía derecha, sin signos de recidiva a nivel del muñón bronquial. Adenopatías mediastínicas. Moderado derrame pleural a izquierda. Leve derrame pericárdico.